Tomografía computada de tórax

Hallazgos:
Examen técnicamente adecuado, con adecuada opacificación de la arteria pulmonar y sus ramas. No se observan defectos de llene en el árbol arterial pulmonar compatibles con trombos. Tronco de la arteria pulmonar de 29 mm de diámetro. Cámaras cardiacas de tamaño conservado, con relación VD/VI < 1. Leve derrame pericárdico. Linfonodos mediastínicos sin cambios. Derrame pleural bilateral moderado, de leve menor cuantía que en estudio previo, sin signos de loculación. Árbol traqueo-bronquial principal permeable. Se ha retirado el tubo traqueal. Disminución de tamaño y densidad de algunos de los focos de los lóbulos superiores y medio con persistencia de otros. Aparición de nuevos focos peribroncovasculares y aumento de tamaño de otros, por ejemplo en la língula y en base del pulmón izquierdo. Esqueleto torácico sin lesiones. Catéteres venosos centrales derecho e izquierdo con extremos distales en vena cava superior.

Impresión:
Examen sin evidencias de tromboembolismo pulmonar. Hallazgos descritos en pulmón son sugerentes de neumonía en organización. Leve disminución del derrame pleural bilateral moderado. Leve derrame pericárdico. Resto del estudio sin cambios significativos.